Informe de TC de tórax
Hallazgos: Árbol tráqueo-bronquial principal permeable. Bronquio para el lóbulo posterior del segmento superior derecho con origen del bronquio intermedio. Grandes vasos mediastínicos de trayecto y calibre normal. Pulmones bien insuflados, sin sombras de condensación ni nódulos. No se observa derrame pleural. No se observa linfonodos mediastínicos mayores a 10 mm. Corazón de tamaño normal.
Impresión: Examen sin hallazgos patológicos.